Informe de TC de tórax

Hallazgos:
Árbol traqueobronquial principal permeable. No se observan imágenes de condensación. Pequeño nódulo subpleural en segmento lingular inferior, de 4 mm. No se observa derrame pleural ni neumotórax. Grandes vasos mediastínicos de trayecto habitual. Pequeña dilatación sacular de la pared lateral del arco aórtico de 10 mm de longitud. Algunas placas de ateroma calcificadas aórticas. Corazón de tamaño normal. No se observa derrame pericárdico. Linfonodos mediastínicos de tamaño normal. Algunos linfonodos pectorales Extensa masa sólida ulcerada en mama derecha, de bordes irregulares, que se extiende hacia los planos profundos comprometiendo los músculos pectoral mayor y menor, asociada a engrosamiento del plano cutáneo. Otras imágenes nodulares sólidas más pequeñas alrededor y entre los planos musculares de similares características.

Impresión:
Extensa masa ulcerada neoplásica mamaria derecha con compromiso de los planos musculares profundos. Pequeño nódulo subpleural lingular de naturaleza indeterminada. Dilatación focal sacular del arco aórtico y ateromatosis aórtica.